Informe de TC de tórax
Hallazgos: Árbol traqueo-bronquial principal permeable. Opacidades reticulares intralobulillares, asociado a bronquioectasias y bronquiolectasias, sin panal. Las alteraciones presentan distribución periférica, con predominio basal. Con respecto a estudio previo no observo variaciones significativas. Sutura parenquimatosa pulmonar en la periferia del lóbulo inferior derecho. Superficie pleural y pericardio sin alteraciones. No se observa derrame pleural. Corazón de tamaño normal. No se observa derrame pericárdico. Grandes vasos mediastínicos calibre normales. Tortuosidad de la arteria carótida derecha Adenopatías paratraqueales no confluentes, sin cambios. No se observa lesiones óseas traumáticas ni destructivas. Espondilosis dorsal multisegmentaria. En imágenes de abdomen superior se observa disminución de la densidad del hígado.
Impresión: Enfermedad pulmonar difusa fibrosa, sin variación morfológica significativa en comparación a estudio previo. Esteatosis hepática difusa.